Hallazgos: Examen técnicamente adecuado, con buena opacificación de la arteria pulmonar y sus ramas. No se observan defectos de llene en el árbol arterial pulmonar compatibles con trombos. Tronco de la arteria pulmonar de 28 mm de diámetro. Flap de disección aórtica conocida que se inicia inmediatamente distal al origen de la arteria subclavia izquierda, extendiéndose hacia la aorta abdominal, sin signos de rotura, sin cambio respecto estudio previo. El resto de los grandes vasos mediastínicos presentan calibre y trayecto normales. Cámaras cardiacas de tamaño conservado, con relación VD/VI < 1. No se observan linfonodos mediastínicos aumentados de tamaño. Superficies pleurales y pericardio sin alteraciones. Árbol traqueo-bronquial principal permeable. No se observan imágenes de condensación ni nódulos sospechosos. Opacidades en vidrio esmerilado mal definidas, de predominio periférico y peribroncovascular, algo más marcado en el estudio previo, asociado a retículo periférico y algunas bronquiolectasias por tracción de predominio de los lóbulos inferiores, sin panal ni gradiente ápico-basal, sin cambios. Esqueleto torácico sin lesiones. Leve cantidad de líquido perihepático, no presente en estudio previo.
Impresión diagnóstica: Examen sin evidencias de tromboembolismo pulmonar. Disección aórtica Stanford B, sin cambios. Hallazgos imagenológicos inespecíficos para neumonía COVID-19. Signos de enfermedad petición difusa, con elementos de fibrosis, sin cambios. Leve ascitis, no presente en estudio previo.